DESCRIPCIÓN DE HALLAZGOS:
Examen técnicamente adecuado, con buena opacificación de la arteria pulmonar y sus ramas. No se observan defectos de llene en el árbol arterial pulmonar compatibles con trombos. Destaca la presencia de una masa perihiliar derecha, de márgenes espiculados, hipodensa, que realza en forma heterogénea con el medio de contraste, localizada entre los segmentos posterior del lóbulo superior derecho y superior del lóbulo inferior derecho, en íntimo contacto con la pared posterior del bronquio principal derecho y del bronquio para el lóbulo superior derecho, sin un plano de clivaje con estas estructuras, determinando una reducción casi total del lumen del último, además de amputar el bronquio para el segmento posterior del lóbulo superior derecho; mide 30 x 30 x 34 mm en sus ejes transverso, anteroposterior y longitudinal respectivamente. Se encuentra en contacto y rodea la rama para el lóbulo superior de la arteria pulmonar y sus ramas segmentarias, pero sin obstruirlas. Determina una atelectasia del segmento posterior del lóbulo superior derecho. Atelectasias subsegmentarias en el segmento anterior del lóbulo superior derecho y en ambos lóbulos inferiores. No se observa focos de condensación ni otros nódulos pulmonares. Adenopatía hiliar derecha de 14 mm. Adenopatías paratraqueales derechas superiores e inferiores, de hasta 11 mm en su eje menor. Grandes vasos mediastínicos de calibre y trayecto conservado. Tronco de la arteria pulmonar de 24 mm de diámetro. Ateromatosis aórtica, con extensión a troncos supra aórticos, destacando la presencia de una placa hipodensa en la arteria subclavia izquierda, que determina una reducción del lumen en aproximadamente un 40%. Cámaras cardiacas de tamaño conservado, con relación VD/VI < 1. Pericardio sin alteraciones. No se observa derrame pleural. Esqueleto torácico sin lesiones traumáticas ni infiltrativas evidentes.

IMPRESIÓN DIAGNÓSTICA:
Examen sin evidencias de tromboembolismo pulmonar. Masa pulmonar de aspecto neoplásico perihiliar derecha, que invade el bronquio para el lóbulo superior y amputa el bronquio del segmento posterior del lóbulo superior derecho, asociada a adenopatías hiliares y mediastínicas.